DESCRIPCIÓN DE HALLAZGOS:
Vía aérea principal permeable. En el lumen de la tráquea a nivel de los troncos supraaórticos se identifica una imagen nodular de 2 mm. No se observa imágenes de condensación. Banda atelectásica de aspecto cicatricial en el lóbulo inferior izquierdo, asociadas a bronquiectasias cilíndricas adyacentes. No se observa derrame pleural ni neumotórax. Grandes vasos mediastínicos de trayecto y calibre conservados. Corazón de tamaño normal. Linfonodos mediastínicos de hasta 10 mm. Nódulos hipodensas en ambos lóbulos tiroideos, el mayor de 5 mm a izquierda. Hernia diafragmática posterior bilateral, con contenido adiposo (Bochdalek). Imagen quística renal derecha de 13 mm.

IMPRESIÓN:
Sin hallazgos sugerentes de diseminación de su enfermedad de base. Atelectasia de aspecto cicatricial en el lóbulo inferior izquierdo asociada a bronquiectasias. Pequeños nódulos tiroideos bilaterales. Quiste renal derecho.